Hallazgos:
Arteria pulmonar permeables y de calibre normal. No se observan defectos de llene endoluminales en ramas principales y segmentarias Campos pulmonares de transparencia normal sin condensaciones. Se observa nodulo de 3 mm en segmento apical del lóbulo superior derecho. No hay derrame pleural. Aorta permeable hasta bifurcación aortica, de calibre normal sin imagen de disección. Se observa además adecuada permeabilidad de sus ramas principales, sin embargo se observa aneurisma trombosado parcialmente de la arterial esplenica distal de 26 mm. Inicdentalmente se observan riñones en herradura.. Higado disminuido de densidad. Vesicular con calculos. Diverticulos en el colon descendente.

Impresión diagnóstica:
Aneurisma de la arteria esplenica parcialmente trombosado. Pequeño nodulo pulmonar derecho inespecifico. Colelitiasis. Diverticulosis. Riñones en herradura. Higado graso